TC de tórax

Hallazgos:
Árbol traqueo-bronquial principal permeable. Los nódulos pulmonares sólidos descritos en estudio previo no han variado de tamaño. Tampoco han aparecido nuevos nódulos. Se ha agregado engrosamiento septal liso de predominio en lóbulos superiores y atelectasias subsegmentarias bibasales. Persisten las áreas de vidrio esmerilado parcheado de predominio basal mayor izquierda, con algunas bronquiectasias por tracción y bandas parenquimatosas con aumento de densidad aunque similar distribución. No se observa panal. Algunos cambios actínicos en la región anterior del lóbulo superior izquierdo comentario. No se observa linfonodos mediastinicos mayores de 10 mm. Superficies pleurales y pericardio sin alteraciones. Grandes vasos mediastínicos de trayecto y calibre normal. Ateromatosis aórtica y de vasos supraaórticos. Corazón de tamaño normal. Esqueleto torácico sin lesiones traumáticas ni destructivas. Nódulos tiroideos hipodensos bilaterales, sin cambios de tamaño. Tornillo en cabeza humeral derecha y clips metálicos en mama izquierda.

Impresión diagnóstica:
Engrosamiento septal que impresiona estar en contexto congestivo. Atelectasias subsegmentarias bibasales no visualizadas en estudio previo. Enfermedad pulmonar intersticial, inespecífica. Nódulos pulmonares naturaleza indeterminada estables. Resto del estudio sin cambios significativos.